TC de tórax
Hallazgos: Árbol traqueo bronquial principal permeable. Nódulos pulmonares bilaterales, la mayoría subpleurales, el mayor a derecha en la base pulmonar, de 6 mm, el resto son menores de 4 mm y no presentan cambios respecto a estudio previo. En ambas bases pulmonares se observan varios micronódulos pulmonares de distribución perilinfática, similares al examen anterior, con aspecto de osificación pulmonar dendriforme idiopática. No se observan focos de condenación. No se identifica derrame pleural ni pericárdico. Cámaras cardíacas de tamaño conservado. Grandes vasos mediastínicos de calibre normal. No se observan linfonodos mediastínicos aumentados de tamaño. Esqueleto óseo sin alteraciones relevantes.
Impresión: Nódulos pulmonares bilaterales, la mayoría subpleurales, sin cambios respecto a estudio previo. Resto del estudio sin cambios respecto a examen anterior.